TC de tórax
Descripción de hallazgos: Vía aérea central permeable. Engrosamiento bronquial difuso. Tenues focos de opacidad bilaterales en vidrio esmerilado de distribución peribroncovascular , algo más abundantes en lóbulo inferior derecho, lóbulo superior derecho y língula. En la base del lóbulo derecho. Masa semana y algunos pequeños focos en lóbulo inferior izquierdo. Múltiples pequeñas opacidades nodulares centrolobulillares en vidrio esmerilado, de predominio en lóbulos superiores y en segmento superior de ambos lóbulos inferiores. También se identifica la presencia de algunos nódulos sólidos bilaterales, con uno de mayor tamaño de 9 mm en segmento superior del lóbulo inferior izquierdo (imagen 123).. Restantes nódulos visualizados miden hasta 6 mm. Discreto patrón de atenuación en mosaico y leve enfisema centroacinar y paraseptal. Superficies pleurales sin alteraciones. Corazón de tamaño normal. No se observa derrame pericárdico. Grandes vasos mediastínicos de trayecto y calibre normales. Placas de ateroma cálcicas en el arco aórtico. No se observan adenopatías mediastínicas, hiliares ni axilares. Tiroides aumentada de volumen a expensas de numerosos nódulos en el lóbulo tiroideo derecho. No se observa lesiones óseas traumáticas ni infiltrativas evidentes.
Impresión: Incontables nódulos centrolobulillares bilaterales, engrosamiento bronquial difuso y algunos signos que sugieren atrapamiento aéreo, hallazgos que impresionan estar en contexto enfermedad relacionada tabaco ( bronquiolitis respiratoria). Leve enfisema pulmonar. Tenues focos de opacidad en vidrio esmerilado peribronquiales, que pueden corresponder a un proceso inflamatorio infeccioso sobreagregado. Nódulos pulmonares sólidos bilaterales de naturaleza indeterminada, con uno de mayor tamaño que se sugiere controlar. Ateromatosis aórtica. Bocio multinodular.